TOMOGRAFÍA COMPUTADA DE TÓRAX
HALLAZGOS: Vía aérea principal permeable. Focos de relleno alveolar nodulares en la periferia del segmento basal posterior del lóbulo inferior izquierdo. No se observa derrame pleural ni neumotórax. Grandes vasos mediastínicos de calibre y trayecto normales. Corazón de tamaño normal. Linfonodos mediastínicos e hiliares de tamaño normal.
IMPRESIÓN: Focos de relleno alveolar en lóbulo inferior izquierdo, posiblemente de naturaleza infecciosa.